TC de tórax
Descripción de hallazgos: Árbol traqueo bronquial principal permeable. Secuelas de traqueostomía. Nódulos calcificados y bronquioectasias retráctiles en lóbulo superior izquierdo, asociadas a disminución de calibre de las estructuras vasculares para dicho lóbulo, de aspecto cicatricial. Tenue opacidad en vidrio esmerilado peribroncovascular en segmento basal anterior del lóbulo inferior derecho. Condensación retráctil de aspecto medial del segmento apical del lóbulo superior derecho, posiblemente secuelar actínica. Opacidad en vidrio esmerilado en el aspecto posterior de los lóbulos inferiores, posiblemente hipoventilatorio. Leve cantidad de enfisema centrolobulillar. No se observan nódulos pulmonares de aspecto sospechoso. Pleura y pericardio sin alteraciones. Corazón de tamaño conservado. Calcificaciones coronarias. Grandes vasos mediastínicos de calibre normal. Ateromatosis aórtica y de vasos supraaórticos. Dilatación de arterias bronquiales izquierdas. No se identifica adenopatías mediastínicas, linfonodo calcificado hiliar izquierdo. Tejido con densidad partes blandas retrotraqueal superior, que disminuye el calibre de la vía aérea, que se extiende hacia anterior y posterior, sin poder determinar un plano de clivaje con la pared de la tráquea ni con el esófago cervical, mide en el plano axial 33 mm. Fractura por aplastamiento y esclerosis de cuerpo vertebral T10. No se observan lesiones óseas de aspecto agresivo. Glándula tiroides heterogénea. Hernia diafragmática en el aspecto lateral izquierdo con ascenso de colon descendente, sin complicaciones.
Impresión: Tejido con densidad partes blandas cervical posterior, de naturaleza indeterminada. Opacidad en vidrio esmerilado en lóbulo inferior derecho, puede corresponder a enfermedad inflamatoria. Enfisema pulmonar. Ateromatosis aórtica, coronaria y de vasos supraaórticos. Fractura por aplastamiento cuerpo vertebral de T10. Hernia diafragmática lateral izquierda. Cambios secuelares en lóbulos superiores.